INFORME DE TC DE TÓRAX
HALLAZGOS: Árbol traqueo-bronquial principal permeable. No se observa imágenes de condensación ni nódulos pulmonares mayores a 5 mm. Nódulo paracisural izquierdo de 3 mm (Imagen 110), de aspecto benigno. Granuloma calcificado de 2 mm en el segmento posterior del lóbulo superior derecho. Derrame pleural laminar bilateral y atelectasia parcial basal derecha, con calcificaciones puntiformes en su espesor y atelectasia parcial del lóbulo medio. Pericardio sin alteraciones. Corazón de tamaño normal. Grandes vasos mediastínicos de trayecto y calibre normales. No se observa linfonodos mediastínicos aumentados de tamaño. Esqueleto torácico sin lesiones traumáticas ni destructivas. Sonda enteral avanzada a abdomen. Leve aumento de tamaño del lóbulo tiroideo derecho, con una calcificación gruesa en su interior.
IMPRESIÓN: Derrame pleural laminar bilateral. Bocio leve.